TC de tórax

Hallazgos:
Cáncer de colon IV en quimioterapia. Hallazgos. Vía aérea principal permeable. No se observa condensaciones ni nódulos pulmonares. No se identifica derrame pleural. Pequeño nódulo hipodenso tiroideo izquierdo. Grandes vasos mediastínicos permeables y de calibre conservado. Reservorio de quimioterapia en región pectoral derecha, con extremo de catéter en vena cava superior. Corazón de tamaño normal, no se observa derrame pericárdico. No se identificaron adenopatías mediastínicas. Sin lesiones óseas de carácter agresivo.

Impresión diagnóstica:
Sin evidencia de diseminación torácica.